TC DE TÓRAX

DESCRIPCIÓN DE HALLAZGOS:
Vía aérea principal permeable, con engrosamiento bronquial difuso. Foco de condensación heterogéneo extenso, con áreas de vidrio esmerilado que compromete los segmentos superior de lóbulo inferior y posterior del lóbulo superior a derecha, cruzando la cisura mayor. Atelectasia parcial de lóbulo inferior derecho y bandas atelectásicas en base izquierda. Pequeño nódulo triangular rodeado de vidrio esmerilado de 6 mm en el segmento lateral del lóbulo medio, inespecífico. Derrame pleural bilateral leve, mayor a derecha. Tronco de arteria pulmonar aumentado de calibre, mide 31 mm. Aorta y troncos supraaórticos de calibre conservado. Catéter venoso de inserción periférica con extremo distal en vena cava superior. Corazón de tamaño conservado. Pericardio sin alteraciones. No se observan linfonodos mediastínicos aumentado de tamaño. Aumento difuso de tamaño de la tiroides. No se observa lesiones óseas destructivas en el esqueleto torácico. Signos de edema del tejido adiposo de la pared torácica.

IMPRESIÓN:
Extenso foco de condensación derecho compatible con neumonía; entre las posibilidades diagnósticas considerar etiología fúngica. Leve derrame pleural bilateral. Dilatación del tronco de la arteria pulmonar. Bocio difuso.